TC de tórax

Hallazgos:
Árbol traqueo-bronquial principal permeable. Pulmones adecuadamente insuflados, sin imágenes de condensación ni nódulos sospechosos. Pequeño nódulo de 3 mm en el segmento basal posterior del lóbulo inferior derecho (imagen 231). Mínimo enfisema pulmonar centrolobulillar. Tenues opacidades en vidrio esmerilado peribroncovasculares en el lóbulo superior izquierdo. Superficies pleurales y pericardio sin alteraciones. Corazón de tamaño normal. Grandes vasos mediastínicos de trayecto y calibre normales. No se observa linfonodos mediastínicos aumentados de tamaño. Hernia hiatal por deslizamiento, con ascenso de la unión gastroesofágica al tórax. Engrosamiento concéntrico de la pared esofágica del tercio superior, sin alteraciones del tejido adiposo circundante. Esqueleto torácico sin lesiones traumáticas ni infiltrativas evidentes.

Impresión diagnóstica:
Hernia hiatal por deslizamiento. Engrosamiento parietal del esófago superior, posiblemente inflamatorio. Tenue vidrio esmerilado del lóbulo superior izquierdo, de aspecto inflamatorio.